TC de tórax

Descripción de hallazgos:
Árbol traqueobronquial principal permeable. Pulmones adecuadamente insuflados, de volumen y arquitectura normales, tenues opacidades centrolobulillares en vidrio esmerilado de lóbulos superiores sugerentes de bronquiolitis. No observo nódulos pulmonares sospechosos. Aorta y arteria pulmonar de calibre normales. Silueta cardíaca de tamaño conservado. No observo adenopatías mediastínicas, ni hiliares. Ateroma leve del arco aórtico. Superficies pleurales, pericardio sin alteraciones.

Impresión:
Sin evidencia de diseminación torácica. Signos de bronquiolitis respiratoria. Ateroma aórtico leve.